TC de tórax
Hallazgos: Arbol traqueo-bronquial permeable. No se observan focos de condensación. Algunas bandas parenquimatosas de aspecto atelectásico basales izquierdas. No se observan nódulos pulmonares de aspecto sospechoso. Superficies pleurales y pericardio sin alteraciones. Grandes vasos mediastínicos de trayecto y calibre normales. Aorta torácica con algunas calcificaciones parietales. No se observa linfonodos mediastínicos aumentados de tamaño. Lesiones osteolíticas difusas en el esqueleto torácico, que comprometen el cuerpo esternal, arcos costales y cuerpos vertebrales dorsales, destacando las de T7, T9 y T12, que se asocian a leve acuñamiento y una lesión insuflante en 7mo arco posterior izquierdo. Fractura no reciente del 5to arco costal posterior izquierdo.
Impresión: Lesiones osteolíticas torácicas que pueden corresponder a implantes secundarios. Como diagnóstico diferencial, considerar mieloma múltiple.